Hallazgos:
Árbol traqueo-bronquial principal permeable. Pulmones insuflados. No se observan focos de condensación. Pequeñas bandas atelectásicas subsegmentarias en ambos lóbulos superiores e inferiores. Múltiples nódulos pulmonares sólidos no calcificados bilaterales, de ubicación subpleural, el mayor en el segmento basal posterior del lóbulo inferior izquierdo, mide 7 mm. Algunos nódulos calcificados bilaterales. Mínimo enfisema centrolobulillar. Superficie pleural y pericárdica sin alteraciones. Corazón de tamaño conservado. Grandes vasos mediastínicos de calibre y trayecto conservado. Ateromatosis cálcica aórtica. Linfonodos mediastínicos de tamaño conservado. Algunos linfonodos hiliares izquierdos y un linfonodo en la ventana aortopulmonar presentan calcificaciones. Tiroides aumentada de tamaño, con nódulos hipodensos de hasta 12 mm y algunas calcificaciones. Esqueleto torácico sin lesiones traumáticas ni sustitutivas.

Impresión:
Múltiples nódulos pulmonares de naturaleza indeterminada. Ateromatosis aórtica. Mínimo enfisema centrolobulillar. Bocio multinodular.